Informe de TC de tórax

Hallazgos:
Vía aérea principal permeable. No se observa focos de condensación ni derrame pleural. Grandes vasos mediastínicos de calibre normal. Corazón de tamaño normal. No se observa adenopatías. El esternón presenta morfología normal, sin signos de pectus excavatum. Leve incurvación escoliótica de columna dorsal media de convexidad derecha. No se observa lesiones traumáticas ni destructivas óseas.

Impresión:
Sin hallazgos de significado patológico específico.